TC de tórax
Hallazgos: Árbol traqueo-bronquial principal permeable. Engrosamiento de la pared bronquial y leves cambios inflamatorios peribronquiales en el lóbulo inferior derecho. Pulmones sin imágenes de condensación. Enfisema paraseptal y centrolobulillar asociado a algunas bulas, distribuido en forma difusa bilateral, acentuado hacia apical. Banda parenquimatosa de aspecto cicatricial en segmento lingular inferior. Se observan nódulos sólidos bilaterales los de mayor tamaño corresponden a nódulos de 5 mm y 6 mm (imagen 116 y 126) en el segmento medial del lóbulo medio, restos de nódulos son menores de 4 mm de diámetro, la mayoría de ellos calcificados en forma difusa, de aspecto benigno. Superficies pleurales y pericardio sin alteraciones. Corazón de tamaño normal. Grandes vasos mediastínicos de trayecto y calibre normales. Calcificaciones parietales aórticas en arterias coronarias. No se observan linfonodos mediastínicos aumentados de tamaño. Esqueleto torácico sin lesiones traumáticas ni infiltrativas evidentes. Colelitiasis como hallazgo incidental.
Impresión diagnóstica: Enfisema pulmonar. Leves cambios neumotórax peribronquial basales derechos. Pequeños nódulos pulmonares de naturaleza indeterminada. Aterosclerosis aórtica y coronaria.